TC de tórax
Descripción de hallazgos: Vía aérea prinicipal permeable. No se observan focos de condensación pulmonares ni nódulos sospechosos. No se observa derrame pleural ni neumotórax. Superficies pleurales y pericardio sin alteraciones. Corazón de tamaño normal. No se observa derrame pericárdico. Tronco de la arteria pulmonar dilatado. Aorta de trayecto y calibre normal. No se observan linfonodos aumentados de tamaño.
Impresión diagnóstica: Estudio sin evidencia de diseminación torácica del primario conocido. Dilatación del tronco de la arteria pulmonar.